Informe de TC de tórax

Hallazgos:
Árbol tráqueo-bronquial principal permeable. Grandes vasos mediastínicos de trayecto y calibre normal. Placas calcificadas en las paredes aorticas. Escasas imágenes de enfisema centroacinar, distribuidas principalmente en los lóbulos superiores. Nódulo de 8 y 7 mm de diámetro en el lobulo medio. Ambos son discretamente aplanados (particularmente el de 7 mm) y dispuesto en forma oblicua en el plano axial, de modo que la medición de densidades pre y post contraste resulta poco confiable. Dos nódulos de 2 mm de diámetro en el lobulo superior derecho. Nódulo de 2 mm de diámetro en el segmento apicoposterior del lobulo superior izquierdo. Nódulo de 3 y otro de 5 mm de diámetro en el segmento lingular superior. No se observa derrame pleural. No se observa linfonodos mediastínicos aumentados de tamaño. Corazón de tamaño normal. En situación paraórtica izquierda y yuxtafrénica, se observa una imagen ovalada de 2,9 cm de diámetro, con densidad líquida y que no refuerza con el medio de contraste.

Impresión diagnóstica:
Escaso enfisema pulmonar. Ateromatosis calcica aortica. Pequeños nódulos pulmonares de naturaleza indeterminada. Imagen quistica paraórtica y supradiafragmática izquierda.